Informe de TC de tórax

Hallazgos:
Artefactos de movimiento que limitan la evaluación. Vía aérea central permeable. Leve dilatación bronquial basal izquierda y ocupación bronquial por secreciones. No se observa focos de condensación. Engrosamiento de las paredes bronquiales algunos tapones mucosos en el lóbulo superior derecho asociado a pequeños nódulos sólidos centrolobulillares en el segmento apical del lóbulo superior derecho. Nódulo sólido de 3,5 mm en el segmento anterior del lóbulo superior derecho (serie 1 imagen 127). Pequeños nódulos sólidos subpleurales de hasta 3 mm en el segmento basal lateral del lóbulo inferior izquierdo. Nódulos sólidos adyacentes a la cisura mayor derecha, de hasta 4 mm (serie 3 imágenes 14 y 73). Superficies pleurales sin alteraciones. Corazón de tamaño normal. Calcificaciones coronarias. Grandes vasos mediastínicos de trayecto calibre normal. Placas de ateroma cálcicas en troncos supraaórticos, arco aórtico y aorta descendente. No se observan adenopatías mediastínicas. No se observa lesiones óseas de aspecto agresivo. Colelitiasis.

Impresión diagnóstica:
Bronquiectasias cilíndricas basales izquierdas. Signos inflamatorios de la vía aérea distal en el lóbulo superior derecho. Ateromatosis aortocoronaria y de troncos supraaórticos.